Antecedentes clínicos de Ca de mama en control. Se dispone tomografía computada previa del 24 de abril del 2018 para comparar. Hallazgos. Tráquea y bronquios de calibre normal, permeables. No se han agregado lesiones nodulares pulmonares ni áreas de condensación. No se observa derrame pleural. Corazón de tamaño normal. Arteria pulmonar de calibre conservado. Aorta de calibre y trayecto normales. Troncos vasculares supraaórticos de calibres conservados. Persisten adenopatías mamarias internas bilaterales de hasta 11 mm a derecha, que no han variado de tamaño respecto del control previo. Persiste además pequeña adenopatía aislada prevascular de 6 mm, sin variación. Linfonodo supraclavicular izquierdo de 4 mm en mediastino paratraqueal, sin cambios. No se han agregado nuevas adenopatías en mediastino ni axilares. Cambios postquirúrgicos de vaciamiento axilar izquierdo. Glándula tiroides sin variación. Prótesis mamaria bilateral de bordes irregulares sin cambios. No se identifican lesiones óseas destructivas.
Impresión: Control Ca de mama. Adenopatías en grupos mamarios internos y prevascular que no han variado respecto del control tomográfico previo. No hay variaciones significativas respecto del control previo.